TC de tórax
Hallazgos: Examen limitado por artefacto de movimiento respiratorio. Árbol traqueo-bronquial principal permeable. Bronquiectasias por tracción ápico posteriores de lóbulo superior izquierdo. Divertículo traqueal posterior derecho, con contenido aéreo. Pulmones adecuadamente insuflados, sin imágenes de condensación. Se identifican dos nódulos de extra yuxtacisurales derechos de 4 mm. Bandas atelectásicas basales derechas. No se observa derrame pleural ni neumotórax. Corazón aumentado de tamaño. Grandes vasos mediastínicos de trayecto y calibre normales. No se observan linfonodos mediastínicos aumentados de tamaño. Esqueleto torácico sin lesiones destructivas. Pequeña hernia hiatal por deslizamiento. Mastectomía derecha.
Impresión: Bronquiectasias por tracción pulmonares izquierdas. Divertículo traqueal sin signos de complicación. Nódulos yuxtacisurales podrían corresponder a linfonodos intrapulmonares. Cardiomegalia. Hernia hiatal sin signos complicación.